INFORME DE TC DE TÓRAX
DESCRIPCIÓN DE HALLAZGOS: Tráquea y bronquios principales permeables, de calibre conservado. Pulmones adecuadamente insuflados. Densidades reticulares predominantemente periféricas y en lóbulos inferiores, asociada a bronquiolectasias por tracción y patron de atenuación en vidrio esmerilado, con zonas de mosaicismo. No se observa panalización. Pequeñas opacidades focales peribroncovasculares, en el lóbulo superior derecho, no visualizadas en examen previo. Nódulos sólidos en el segmento ápico posterior del lóbulo superior izquierdo y en el segmento posterior del lóbulo superior derecho, de 6 mm y 9 mm, respectivamente, sin cambios respecto a examen previo. Nódulo solido de 4mm en segmento basal anterior derecho, no presente en estudio anterior. Estructuras vasculares de calibre normal. No se observan linfonodos mayores a 10 mm. No se observa derrame pleural. Corazón de tamaño normal. Hernia hiatal.
IMPRESIÓN DIAGNÓSTICA: Control de nódulos pulmonares, de aspecto benigno, sin cambios respecto a examen previo. Signos de enfermedad pulmonar difusa con elementos de fibrosis y mosaico, que puede corresponder a alveolitos extrinseca. Nódulo sólido en segmento basal anterior del lóbulo inferior derecho de aparición reciente. Hernia hiatal.